Hallazgos:
Examen técnicamente adecuado, con buena opacificación de la arteria pulmonar y sus ramas. No se observan defectos de llene en el árbol arterial pulmonar compatibles con trombos. Tronco de la arteria pulmonar de 29 mm de diámetro. Cámaras cardiacas de tamaño conservado, con relación VD/VI < 1. Grandes vasos mediastínicos sin alteraciones. Calcificaciones parietales aórticas. No se observan linfonodos mediastínicos aumentados de tamaño. Superficies pleurales y pericardio sin alteraciones. Árbol traqueo-bronquial principal permeable. Pulmones adecuadamente insuflados, sin imágenes de condensación ni nódulos. Algunas pequeñas opacidades nodulares y reticulares confluentes en la base pulmonar derecha. Atelectasias subsegmentarias bibasales. Enfisema centrolobulillar de predominio en segmentos apicales. Hernias diafragmáticas posterolaterales, con contenido adiposo, de mayor tamaño a izquierda. Esqueleto torácico sin lesiones traumáticas ni infiltrativas evidentes. Cambios postquirúrgicos aparentemente de cirugía bariatrica resectiva, con reservorio ascendido.

Impresión:
Examen sin evidencias de tromboembolismo pulmonar. Opacidades basales derechas que pueden estar en contexto inflamatorio-infeccioso. Correlacionar con exámenes de laboratorio. Enfisema centrolobulillar.